TC de tórax

Hallazgos:
Árbol traqueo-bronquial principal permeable. Pulmones hipoinsuflados. No se observan imágenes de condensación. Nódulo de 5 mm en el segmento superior del lóbulo inferior derecho, adyacente a la cisura mayor. Múltiples nódulos de hasta 3 mm en relación a ambas cisuras mayores. Opacidades reticulares bibasales, en zona declive, inespecíficas. Engrosamiento pleural posterior derecho, irregular, que realza con contraste. Pericardio sin alteraciones. Corazón de tamaño normal. Grandes vasos mediastínicos de trayecto y calibre normales. No se observan linfonodos mediastínicos aumentados de tamaño. Lesiones escleróticas difusas, predominantemente en esqueleto axial, sin fracturas evidentes. Nódulo sólido tiroideo derecho, de 22 mm de diámetro.

Impresión:
Nódulos pulmonares bilaterales, de naturaleza indeterminada. Engrosamiento pleural posterior derecho. Lesiones escleróticas difusas esqueléticas. Nódulo tiroideo derecho.